Tomografía computada de tórax

Hallazgos:
Vía aérea central permeable, no observo bronquiectasias. Se ha resuelto en su mayor parte el derrame pleural izquierdo, con la consecuente reexpansión del lóbulo inferior izquierdo, opacidades residuales lineales y en banda de aspecto atelectásico. Leve derrame pleural izquierdo residual con pequeños bolsillos intra cisurales, y algunas burbujas de gas aisladas. Cambios postquirúrgicos en la pared torácica inferior izquierda con trayectos tubulares, sin evidencia de colecciones en la pared. La condensación nodular del lóbulo superior derecho ha disminuido significativamente, opacidad residual tenue y mal delimitada en vidrio esmerilado. No observo adenopatías mediastínicas. Aorta y arteria pulmonar de calibre normales, corazón levemente aumentado de tamaño. No hay derrame pericárdico. No se demostró lesiones óseas destructivas.

Impresión diagnóstica:
Resolución de condensación nodular del lóbulo superior derecho y del derrame pleural izquierdo organizado, leve derrame residual con componente intracisural. Múltiples bandas de atelectasia organizada en las bases pulmonares, mayor a izquierda.